Hallazgos: Vía aérea principal permeable, con secreciones abundantes en la tráquea superior. Algunas impactaciones mucosas en la vía aérea distal de los lóbulos inferiores. No se observa focos de condensación. Bandas atelectásicas bibasales. Leve enfisema pulmonar. Lobulillo de menor densidad en el parénquima del lóbulo inferior izquierdo oligovascular, de aproximadamente 48 mm, inespecífico. No se identifica nódulos de aspecto sospechoso. Leve engrosamiento septal liso en el lóbulo superior derecho. Nódulo tiroideo derecho parcialmente calcificado. Grandes vasos mediastínicos permeables. Aumento de calibre del tronco arteria pulmonar, mide 34 mm. Imágenes hipodensas en el lumen de las ramas de arteria pulmonar para los segmentos basales lateral y anteromedial del lóbulo inferior izquierdo. Placas de ateroma calcificadas parietales aórticas y en troncos supraaórticos. Leve dilatación del VD. Leve derrame pericárdico. No se observa adenopatías. Derrame pleural laminar bilateral. Catéter yugular derecho con extremo distal en vena cava superior. No se observa lesiones óseas de tipo infiltrativo. Secuelas de fracturas costales anteriores bilaterales.
Impresión: Dilatación del tronco arterial pulmonar y ventricular derecha, sugerentes de hipertensión pulmonar. Imágenes sugerentes de tromboembolismo pulmonar segmentario basal izquierdo, en este estudio no angiográfico. Leve derrame pericárdico y derrame pleural laminar bilateral. Ateromatosis aórtica. Leve enfisema pulmonar. Nódulo tiroideo derecho.